Tomografía computada de tórax

Hallazgos:
Árbol tráqueo-bronquial principal permeable. Enfisema centroacinar bilateral, de predominio hacia el lóbulo superior derecho. No se observan focos de condensación. Nódulo de 2 mm en el lóbulo superior izquierdo (imagen 97), inespecífico. No se observa derrame pleural. Corazón de tamaño normal. Pericardio sin alteraciones Grandes vasos mediastínicos de trayecto y calibre conservados. Ateromatosis cálcica de vasos supraaórticos, cayado aórtico, aorta torácica descendente y de arteria coronaria izquierda. No se observan linfonodos mediastínicos aumentados de tamaño, algunos de ellos calcificados en la región hiliar derecha, reflejando enfermedad granulomatosa previa. No se observan lesiones óseas traumáticas ni destructivas en el esqueleto torácico. Elementos de artrodesis en cuerpo lumbar L3. Marcada osteocondrosis y espondilosis dorsal.

Impresión:
Enfisema pulmonar. Nódulo pulmonar izquierdo, inespecífico. Ateromatosis aórtica de vasos supraaórticos y coronaria izquierda.